Antecedentes: Neoplasia de colon. Quimioterapia. Se compara con tomografía de mayo de 2018.
Hallazgos: Tráquea y bronquios permeables. Cambios fibrosos apicales sin variaciones. En nódulo del lóbulo superior derecho, mide 15 mm, sin variaciones (imagen 115). El nódulo del lóbulo inferior izquierdo no presenta cambios con mide 21 mm (imagen 255). No han aparecido otros nódulos ni focos de condensación. Superficies pleurales normales. Aorta torácica y arteria pulmonar de calibre conservado. Vía venosa en vena cava superior. Corazón aumentado de tamaño a expensas de las cavidades izquierdas. No se observan adenopatías hiliares o mediastínicas. Linfonodos cervicales inferiores y axilares normales. Lesión ósea expansiva de la onceava y doceava costilla izquierda compatible con implantes secundarios. Suturas metálicas esternales
Impresión: Nódulos pulmonares sin cambios. Lesiones óseas expansivas izquierdas también sin variaciones.